TC de tórax

Descripción de hallazgos:
Tráquea y bronquios principales permeables. No se observan focos de condensación pulmonar. Tampoco nódulos pulmonares sospechosos. Pleura y pericardio sin alteraciones. Corazón de tamaño normal. Grandes vasos mediastínicos de trayecto y calibre normales. No se identifican linfonodos mediastínicos ni hiliares aumentados de tamaño. Secuela fractura antigua en el décimo arco costal derecho. Fenómenos osteocondroticos intervertebrales asociado a escoliosis de los cuerpos vertebrales dorsales, sin cambios. Tendinopatía cálcica del supraespinoso derecho. Persisten imágenes calcificadas hepáticas, sin variación.

Impresión diagnóstica:
Examen sin evidencias de fracturas recientes. No hay variación respecto del control previo.